Informe de TC de tórax

Hallazgos:
Extenso opacidad con aspecto de masa en el lóbulo superior izquierdo, con amputación de algunos bronquios subsegmentarios e importante disminución de calibre del bronquio lobar superior izquierdo y de la división superior de este bronquio. Se extiende desde el hilio hasta la superficie pleural, con la que contacta ampliamente El parénquima del lóbulo superior izquierdo adyacente a esta lesión presenta un patrón de atenuación reticular y en “vidrio esmerilado que sugiere compromiso intersticial. Escasas imágenes de enfisema centrolobulillar. Numerosas adenopatías mediastínicas en el espacio prevascular, paratraqueales bilaterales y subcarinales. Los de mayor tamaño alcanzan hasta 3 cm de diámetro en el lado derecho. En el lóbulo medio se observa aumento de grosor nodular de septos interlobulillares. Nodulo de 4 mm de diámetro en el segmento basal anterior del lobulo inferior derecho, adosado a la cisura. Derrame pleural izquierdo de moderada cuantía. Calcificaciones parietales aórticas. Cámaras cardíacas de tamaño normal. No se observa derrame pericárdico. En la porción visible del abdomen se observa cálculos en la vesícula biliar.

Impresión diagnóstica:
Extensa condensación del lóbulo superior izquierdo de aspecto neoplásico. Adenopatías mediastínicas ipsi y contralaterales a la lesión pulmonar. Patrón septal en el lóbulo medio compatible con linfangitis carcinomatosa.